Informe de TC de tórax
Descripción de hallazgos: Arbol tráqueo bronquial principal permeable. Corazón de tamaño normal. No se identifica derrame pericárdico. Aorta y troncos supraaórticos principales permeables, de calibre conservado. No se identifican adenopatías mediastínicas. No se identifican focos de condensación. No se observan nódulos mayores de 3 mm. No se identifica derrame pleural ni neumotórax.
Impresión diagnóstica: Examen sin hallazgos significativos.